INFORME DE TC DE TÓRAX

HALLAZGOS:
Examen técnicamente adecuado, con buena opacificación de la arteria pulmonar y sus ramas. En la rama del segmento superior del lóbulo inferior derecho, se observa un defecto de llene endovascular compatible con trombo. Tronco de la arteria pulmonar de 30 mm de diámetro. Relación VD/VI < 1. Ambos valores en rango normal. Grandes vasos mediastínicos sin alteraciones. Linfonodos mediastínicos de tamaño normal. Corazón de tamaño normal. Árbol traqueo-bronquial principal permeable. Esófago distal dilatado, con sonda enteral en su lumen. Gran hernia hiatal con ascenso completo del estómago, que se encuentra sobredistendido y con contenido líquido, con aparente rotación organoaxial de este. Pulmones poco insuflados, con derrame pleural bilateral, moderado a derecha y leve a izquierda, con condensaciones atelectásicas basales. Esqueleto torácico sin lesiones.

IMPRESIÓN DIAGNÓSTICA:
Tromboembolismo pulmonar de la rama para el segmento de superior del lóbulo inferior derecho, sin signos de hipertensión pulmonar. Hernia hiatal gigante con estómago intratorácico. Derrame pleural bilateral asociado a condensaciones atelectásicas basales.